TC de tórax

Descripción de hallazgos:
Arbol tráqueo bronquial principal permeable. Pulmones bien insuflados, con densidades reticulares bibasales, de predominio hacia la periferia, asociado a bronquiectasias y bronquioelectasias por tracción, indicador de fibrosis. No se identifica patrón en panal. En el segmento basal anterior del LID se identifica una opacidad mal definida, de 12 mm, de aspecto inespecífico, no presente en tomografía previa. No se observa derrame pleural ni pericárdico. Linfonodos mediastínicos menores de 10 mm. Grandes vasos de trayecto y calibre normal, con pequeñas calcificaciones parietales de la aorta. Corazón de tamaño aumentado.

Impresión:
Hallazgos compatibles con enfermedad pulmonar difusa secundaria a enfermedad del colágeno, posiblemente NSIP fibrosa. Opacidad del LID de aspecto inespecífico, que se sugiere controlar (puede corresponder a lesión inflamatoria vs lesión neoplásica). Cardiomegalia.